TOMOGRAFÍA COMPUTADA DE TÓRAX

DESCRIPCIÓN DE HALLAZGOS:
Tráquea y bronquios permeables, de calibre conservado. Escasas imágenes de enfisema pulmonar en los lóbulos superiores. Condensación en los segmentos basales de ambos lóbulos inferiores levemente mayor a izquierda. Opacidades lineales de aspecto atelectásico subsegmentario en estos mismos segmentos. Leve derrame pleural bilateral simétrico. Grandes vasos de trayecto y calibre conservado. Corazón de tamaño normal. Pericardio sin alteraciones. Linfonodos hiliares y mediastínicos de tamaño normal.

IMPRESIÓN:
Condensación basal bilateral. Leve derrame pleural bilateral.